TOMOGRAFÍA COMPUTADA DE TÓRAX
HALLAZGOS: Arbol tráqueo-bronquial principal permeable, de calibre conservado. No se observan imágenes de condensación. Banda atelectásica basal del lóbulo superior izquierdo. Engrosamiento liso de los septos interlobulillares del LSD, asociado a algunas opacidades en vidrio esmerilado. Superficies pleurales y pericardio sin alteraciones. Severa cardiomegalia global. Tronco de la arteria pulmonar aumentado de calibre, mide hasta 33 mm. Aorta de calibre y trayecto normal, con placas calcificadas parietales. No se observan linfonodos mediastínicos aumentados de tamaño. Esqueleto torácico sin lesiones traumáticas ni destructivas evidentes. Algunos nódulos pulmonares calcificados el mayor de ellos de hasta 5 mm en el segmento basal posterior del lóbulo inferior derecho. Leve derrame pleural derecho.
IMPRESIÓN: Cardiomegalia, signos de hipertensión y edema pulmonar. Ateromatosis aórtica. Nódulos calcificados pulmonares, de aspecto benigno. Leve derrame pleural derecho.